Tomografía computada de tórax
Descripción de hallazgos: Examen técnicamente adecuado, con buena opacificación de la arteria pulmonar y sus ramas. No se observan defectos de llene en el árbol arterial pulmonar compatibles con trombos. Tronco de la arteria pulmonar de aproximadamente 33 mm de diámetro. Cámaras cardiacas de tamaño conservado, con relación VD/VI < 1. Imágenes hipodensas heterogéneas en la aurícula derecha, que pueden corresponder a artefactos de flujo o a presencia de trombos intracavitarios. El resto de los grandes vasos mediastínicos de calibre y trayecto normal. Ateromatosis calcificada aórtica. No se identifican adenopatías mediastínicas No se observa derrame pericárdico. Leve a moderado engrosamiento nodular e irregular de la pleura, circunferencial, que compromete sus porciones mediastínica y de la pared torácica. Numerosas masas pulmonares confluentes que se en el lóbulo medio e inferior inferior derechos, de densidad heterogénea, algunas aspecto necrótico y que infiltran parcialmente los bronquios segmentarios, contactan el pericardio adyacente y se extiende al espacio prevertebral subcarinal. Opacidades parenquimatosas de relleno alveolar confluyentes que se extiende en el segmento ápico posterior y en el lóbulo inferior izquierdos Opacidades parcheadas en vidrio esmerilado en el segmento anterior del lóbulo superior izquierdo. Resto del árbol traqueo-bronquial principal permeable. Esqueleto torácico sin lesiones óseas destructivas
Impresión diagnóstica: Examen sin evidencias de tromboembolismo pulmonar. Dilatación del tronco arteria pulmonar, que puede corresponder a algunos signos de hipertensión pulmonar Engrosamiento pleural circunferencial en el campo pulmonar derecho, de aspecto neoplásico, asociado a masas intrapulmonares ipsilaterales, que se extienden al mediastino posterior, infiltran bronquios segmentarios y contactan el pericardio adyacente. Opacidades parenquimatosas peribroncovasculares el campo pulmonar izquierdo, que pueden corresponder etiología inflamatoria, infecciosa, congestiva, hemorrágica o diseminación metastásica.